Hallazgos: Vía venosa central ingresando por la vena subclavia derecha y con su extremo distal en aurícula derecha. Traqueostomia bien situada con su extremo distal a 1 cm de la carina. Se ha retirado el tubo de drenaje derecho. A izquierda persisten dos tubos de drenaje con sus extremos en similares posiciones. Sonda enteral con extremo infradiaragmático. Pulmones hipoinsuflados con focos atelectásicos en ambos lóbulos inferiores, mayor a izquierda, sin cambios. Persiste el derrame pleural derecho encapsulado, de similar magnitud que en examen previo, asociado a realce pleural y burbujas de gas. A izquierda se observa mínima disminución del derrame pleural loculado. Colección mediastínica hidroaérea periesofágica en su aspecto inferior, de contenido mayoritariamente aereo, sin variaciones significativas. Mínimo neumotórax izquierdo, sin cambios significativos. Fractura del 9º arco costal posterior izquierdo, con incipiente consolidación osea exuberante. Resto del examen sin cambios significativos
Impresión: Mínima disminución del derrame pleural izquierdo. Resto sin cambios significativos.